DESCRIPCIÓN DE HALLAZGOS: Acentuado enfisema pulmonar. Densidades centro lobulillares en ambos lóbulos inferiores algo más confluentes a izquierda, algunas con configuracion en árbol en brote y otras constituyendo pequeños focos de condensación lobulillar. Derrame pleural laminar a izquierda. El árbol tráqueo bronquial principal se observa permeable. El mediastino se observa numerosos linfonodos algunos discretamente aumentados de tamaño en situación tráqueo bronquial izquierda. Calcificaciones parietales aórticas. Stent coronario en arteria coronaria descendente anterior izquierda. Cámara cardiaca de tamaño normal. Derrame pericárdico laminar.
IMPRESIÓN: Las alteraciones pulmonares descritas son compatibles con bronquiolitis infecciosa. Adenopatías mediastínicas posiblemente reactivas.